Tomografía computada de tórax
Hallazgos: Árbol traqueo-bronquial principal permeable. Parénquima sin imágenes de condensación. Opacidad nodular mal definida en vidrio esmerilado en segmento anterior del lóbulo superior izquierdo de aproximadamente 5 mm y adyacente a estructuras broncovasculares (imagen 65). Imagen cistoídea de 5 mm, de paredes discretamente engrosadas, también en segmento anterior del lóbulo superior izquierdo (imagen 65). Superficie pleural y pericardio sin alteraciones. Corazón de tamaño normal. Grandes vasos mediastínicos de calibre conservado. Como variante anatómica se observa origen común de la carótida izquierda y el tronco braquiocefálico. Esófago dilatado, grosor parietal conservado y con contenido líquido. No se observan linfonodos mediastínicos ni hiliares aumentadas de tamaño. No se identifican lesiones óseas traumáticas ni destructivas evidentes en el esqueleto torácico.
Impresión: Opacidad nodular en vidrio esmerilado en lóbulo superior izquierdo, de naturaleza indeterminada. Pudiera ser de origen inflamatorio, aunque dado antecedentes de neoplasia conocida se sugiere controlar. Lesión de aspecto quístico en lóbulo superior izquierdo, que se sugiere controlar.